Informe de TC de tórax

Hallazgos:
Árbol tráqueo-bronquial principal permeable. No se observa focos de condensación. Pequeños nódulos cisurales bilaterales con aspecto de linfonodos. Ya no observan los nódulos en vidrio esmerilado del LII (imagen 227 del examen previo). Atelectasias subsegmentarias en lóbulo inferior derecho y língula. Superficies pleurales y pericardio sin alteraciones. Corazón de tamaño normal. Ateromatosis cálcica de arterias coronarias. Aorta torácica de trayecto y calibre normal, con calcificaciones parietales. No se observa linfonodos mediastínicos aumentados de tamaño. Cambios postquirúrgicos y elementos metálicos de sutura en esófago distal. Esqueleto torácico sin lesiones destructivas ni infiltrativas evidentes.

Impresión:
Resolución de los nódulos en vidrio esmerilado que se controlan. Ateromatosis cálcica aortocoronaria.